TC DE TÓRAX
HALLAZGOS: Tráquea y bronquios principales permeables. No se observa focos de condensación. No se observa nódulos pulmonares sospechosos. Superficie pleural y pericárdica de aspecto normal. Grandes vasos mediastínicos de calibre normal. Como variante anatómica se observa emergencia de arteria vertebral izquierda desde arco aórtico. Corazón de tamaño normal. No se observa linfonodos mediastínicos aumentados de tamaño. Calcificación densa en las partes blandas de la región axilar izquierda. No se observan lesiones óseas infiltrativas ni traumáticas evidentes.
IMPRESIÓN DIAGNÓSTICA: Sin hallazgos patológicos.